INFORME DE TC DE TÓRAX

HALLAZGOS:
Árbol traqueobronquial principal permeable. Pequeños nódulos pulmonares bilaterales, el mayor de 6 mm en el lóbulo medio, sin cambios respecto a estudio previo. No se observa imágenes de condensación ni han aparecido otros nódulos. Superficies pleurales y pericardio sin alteraciones. Corazón de tamaño normal. Ateromatosis coronaria. Grandes vasos mediastínicos de calibre y trayecto conservado. Calcificaciones parietales aórticas. Reservorio de quimioterapia pectoral derecho con catéter yugular derecho con extremo distal en aurícula derecha. No se observa adenopatías mediastínicas. Esófago dilatado con pequeña hernia de hiatal por deslizamiento. Cambios degenerativos en columna dorsolumbar. No se evidencia imágenes infiltrativas evidentes.

IMPRESIÓN:
Pequeños nódulos pulmonares bilaterales sin cambios respecto estudio previo. Pequeña hernia hiatal. Ateromatosis aortocoronaria.